Informe de TC de tórax

Hallazgos:
Árbol traqueo-bronquial principal permeable. Moderado derrame pleural bilateral mayor a izquierda, con atelectasia pasiva de segmentos basales laterales y posteriores de ambos lóbulos inferiores. Enfisema centrolobulillar asociado a pequeños quistes de paredes finas. Leve derrame pericardico. Corazón de tamaño normal. Ateromatosis de arterias coronarias. Grandes vasos mediastínicos de trayecto y calibre normales. Calcificaciones parietales de aorta y troncos supra-aorticos. No se observan linfonodos mediastínicos aumentados de tamaño. No se identifican lesiones óseas de aspecto agresivo. Moderado neumoperitoneo.

Impresión:
Moderado derrame pleural bilateral mayor a izquierda. Enfisema pulmonar y enfermedad pulmonar quística. Ateromatosis coronaria, aortica y de troncos supra-aorticos. Moderado neumoperitoneo, residual?, correlacionar con antecedentes clínicos.